Informe de TC de tórax
Descripción de hallazgos: Árbol traqueo-bronquial principal permeable. Pulmones adecuadamente insuflados, sin imágenes de condensación. Nódulo triangular subpleural de 3 mm en LM (imagen 58) compatible con linfonodo. Superficies pleurales y pericardio sin alteraciones. Corazón de tamaño normal. Grandes vasos mediastínicos de trayecto y calibre normales. No se observan linfonodos mediastínicos aumentados de tamaño. Esqueleto torácico sin lesiones traumáticas ni infiltrativas evidentes. Articulacion costo-costal izquierda entre el 5to y 6to arco costales posterior con algunos cambios degenerativos. En imágenes de abdomen superior destacan un nódulo de 15 mm en glándula suprarrenal izquierda, con densidad espontánea aproximadamente 30 UH, y un cálculo calicilar izquierdo.
Impresión diagnóstica: Sin evidencia de diseminación torácica. Nódulo suprarrenal izquierdo que se sugiere estudiar dirigidamente. Litiasis renal izquierda.